TC de tórax

Hallazgos:
Árbol traqueo-bronquial principal permeable. Pulmones sin imágenes de condensación ni nódulos. Banda atelectásica basal izquierda. Corazón de tamaño normal. Superficies pleurales y pericardio sin alteraciones. Grandes vasos mediastínicos de trayecto y calibre normales. Reservorio de quimioterapia en pared torácica superior izquierda, con catéter subclavio izquierdo con su extremo en vena cava superior. Dilatación con nivel hidroaéreo y con retención de contenido a nivel del esófago cervical y porción proximal del esófago torácico, con zona de cambio de calibre y leve engrosamiento parietal a nivel de la anastomosis esófago-gástrica, sin cambios significativos respecto a examen previo. Hacia distal el estómago ascendido presenta paredes de grosor conservado. Se observan adenopatías mediastínicas a nivel subaórtico de 20 mm (en estudio previo medía 17 mm), subcarinal, de 23 mm (en estudio previo medía 23 mm), paratraqueal inferior izquierda de 11 mm (en estudio previo medía 11 mm). Existe además una adenopatía supraclavicular izquierda de 13 mm, no visualizada en examen previo. Remanente tímico aumentado de tamaño, similar a examen previo, sin nódulos ni masas intratímicas. Glándula tiroides de aspecto nodular, con calcificación en el lóbulo derecho, similar a examen previo. Esqueleto torácico sin alteraciones significativas.

Impresión diagnóstica:
Control de cáncer de la unión gastro-esofágica con zona de cambio de calibre y retención de contenido hacia proximal de la anastomosis esófago-gástrica, compatible con estenosis a este nivel, sin cambios significativos respecto a examen previo. Aumento de tamaño de adenopatía mediastínica subaórtica y aparición de adenopatía supraclavicular izquierda. Bocio nodular, estable respecto a control previo. Hiperplasia tímica, estable respecto a control previo.